Tomografía computada de tórax

Hallazgos:
Estudio limitado por artefacto de movimiento. Árbol traqueo-bronquial principal permeable. Numerosas pequeñas opacidades nodulares y focos en vidrio de esmerilado bilaterales de distribución predominante peribroncovascular, algunas con configuración de árbol en brote. Atelectasia de subsegmentaria bibasales, mayores a izquierda. Leve derrame pleural bilateral mayor a izquierda. Corazón de tamaño normal. Placas cálcicas en vasos coronarios izquierdos. Pericardio sin alteraciones. Grandes vasos mediastínicos de trayecto normal. Tronco la arteria pulmonar mide 30 mm. Relación tronco arteria pulmonar /aorta menor de 1. No identifico linfonodos mediastínicos aumentados de tamaño. Esqueleto torácico sin lesiones óseas traumáticas ni destructivas. Espondilosis dorsal multisegmentaria. Sonda enteral cursando por esófago con extremo distal avanzado al abdomen. Catéter venoso derecho con extremo distal en la vena cava superior. Glándula tiroides aumentada de tamaño, con nódulos hipodensos derechos.

Impresión:
Pequeños opacidades nodulares y focos en vidrio esmerilado bilaterales de aspecto inflamatorio infeccioso. Leve derrame pleural bilateral. Ateromatosis aortocoronaria. Bocio multinodular.